TC de tórax
Hallazgos: Árbol tráqueo-bronquial principal permeable. Grandes vasos mediastínicos de trayecto y calibre normal, persiste dilatación de ambas arterias bronquiales, sin cambios en comparación a examen previo. Pulmones bien insuflados, sin imágenes de condensación ni nódulos sospechosos. No se observa derrame pleural. No se observa linfonodos mediastínicos aumentados de tamaño. Corazón de tamaño normal.
Impresión: Examen sin evidencias de diseminación torácica de su patología de base. Dilatación de arterias bronquiales, inespecífica, sin cambios.